TOMOGRAFÍA COMPUTADA DE TÓRAX

HALLAZGOS:
Árbol traqueo-bronquial principal permeable, con engrosamiento difuso de las paredes bronquiales. No se observa imágenes de condensación ni nódulos pulmonares sospechosos. Moderado enfisema paraseptal y centrolobulillar de predominio en lóbulos superiores. Engrosamiento intersticial y retículo periférico de predominio en los segmentos posteriores. Superficies pleurales y pericardio sin alteraciones. Corazón de tamaño normal. Grandes vasos mediastínicos de trayecto y calibre normales. Placas de ateroma parcialmente calcificadas en el arco aórtico y aorta abdominal, algunas de ellas de contorno irregular. incidentalmente se observa dilatación de la aorta abdominal infrarrenal en el segmento visible. No se observa linfonodos mediastínicos aumentados de tamaño. Esófago torácico de morfología y grosor conservado. Esqueleto torácico sin lesiones traumáticas ni infiltrativas evidentes.

IMPRESIÓN DIAGNÓSTICA:
Enfisema pulmonar. Signos de enfermedad pulmonar intersticial asociada al tabaco. Dilatación de aorta abdominal infrarrenal.